TC de tórax

Hallazgos:
Tráquea y bronquios principales permeables. Enfisema pulmonar leve de distribución preferente centrolobulillar de predominio en lóbulos superiores. Los focos de opacidad en árbol en brote de los segmentos basales de ambos lóbulos inferiores, así como los nódulos descritos en estudio previo en esta ubicación se han resuelto, con muy escasas opacidades residuales. En el segmento anterior del lóbulo superior derecho, lóbulo medio y língula se ha hecho evidentes opacidades micronodulares agrupadas, que no estaban presentes en estudio previo, inclusive algunos nódulos cisurales. Nódulo de 5 mm en segmento inferior de la língula (imagen 209) sin cambios respecto estudio previo No se observa linfonodos mediastínicos mayores de 10 mm, persiste linfonodo paratraqueal inferior derecho de hasta 9 mm de diámetro corto, sin variaciones. Adenopatías hiliares bilaterales de hasta 10 mm, aparentemente sin cambios con respecto a estudio previo (dicho estudio sin medio de contraste). Superficies pleurales, pericardio sin alteraciones. Corazón y grandes vasos mediastino de calibre y trayecto normales. No se demostró lesiones óseas destructivas.

Impresión diagnóstica:
Resolución de focos de bronquiolitis y opacidades nodulares de lóbulos inferiores, escasas opacidades residuales a este nivel. Aparición de nuevas opacidades micronodulares agrupadas de predominio en lóbulo superior derecho y lóbulo medio, asociadas a adenopatías hiliares bilaterales, plantean sarcoidosis. Nódulo pulmonar indeterminado, estable.